INFORME DE TC DE TÓRAX

HALLAZGOS:
Examen técnicamente adecuado, con buena opacificación de la arteria pulmonar y sus ramas. No se observan defectos de llene en el árbol arterial pulmonar compatibles con trombos. Tronco de la arteria pulmonar de 23 mm de diámetro. Cámaras cardiacas de tamaño conservado, con relación VD/VI < 1. Grandes vasos mediastínicos sin alteraciones. No se observan linfonodos mediastínicos ni hiliares aumentados de tamaño. Superficies pleurales y pericardio sin alteraciones. Árbol traqueo-bronquial principal permeable. Pulmones adecuadamente insuflados, sin imágenes de condensación ni nódulos de aspecto sospechoso. Lesiones escleróticas en algunos cuerpos vertebrales dorsolumbares que puede estar en contexto de compromiso secundario.

IMPRESIÓN:
Examen sin evidencias de tromboembolismo pulmonar. Lesiones escleróticas en columna dorsolumbar, pueden estar en contexto de compromiso secundario.